Informe de TC de tórax

Hallazgos:
Vía aérea principal permeable. Divertículo traqueal posterosuperior derecho. Pequeñas impactaciones mucosas en la vía aérea periférica. No se observa focos de condensación. Nódulos centrolobulillares con distribución "en árbol en brote" en el segmento posterior del lóbulo superior derecho asociados a leve engrosamiento de la pared bronquial. Atelectasia subsegmentaria lingular. Tenue patrón de atenuación en mosaico pulmonar bilateral. No se observa derrame pleural. Grandes vasos mediastínicos permeables y de calibre conservado. Placas de ateroma parcialmente calcificadas aórticas y los troncos supraaórticos. Reservorio de quimioterapia en pared torácica anterior derecha con catéter con extremo distal en la vena cava superior. Corazón con leve aumento de tamaño de las aurículas. No se observa derrame pericárdico. Linfonodos mediastínicos de tamaño normal. Esqueleto torácico sin lesiones infiltrativas.

Impresión:
Sin evidencias de diseminación secundaria. Hallazgos compatibles con bronquiolitis infecciosa del lóbulo superior derecho. Signos de enfermedad de la vía aérea pequeña. Ateromatosis aórtica.